Informe de TC de tórax

Hallazgos:
Árbol traqueo-bronquial principal permeable. Pulmones moderadamente insuflados, sin imágenes de condensación. Patrón de atenuación en mosaico, que pueden corresponder a cambios inflamatorios o obstructivos de la vía aérea Pequeñas atelectasias subsegmentarias en segmentos postero-basales de ambos campos pulmonares, de aspecto hipoventilatorio. Granuloma calcificado en la língula de 7 mm (imagen 130). Superficies pleurales y pericardio sin alteraciones. Corazón de tamaño normal. Elongación de la aorta. Placas de ateroma-calcificado de arterias aorta y coronarias Grandes vasos mediastínicos calibre normales, como variante anatómica se observa origen común de tronco braquiocefálico y la arteria carótida común izquierda. No se observan linfonodos mediastínicos aumentados de tamaño. Columna dorsal con cambios degenerativos multisegmentarios. Quistes renales.

Impresión:
Atenuación en mosaico que puede corresponder a cambios inflamatorios u obstructivos de la vía aérea. Ateromatosisaórtica y coronaria.